Informe de TC de tórax
Antecedentes clínicos de Tu de la unión gastroesofágica en control. Daño hepático crónico. Hallazgos. Tráquea y bronquios de calibre normal, permeables. Rellene bronquiolar distal asociado a pequeños focos de condensación y atelectasias subsegmentarias en segmento apicoposterior del lóbulo superior izquierdo. Se observa además compromiso bronquiolar en segmento medial del lóbulo medio y en menor medida en segmentos basales del lóbulo inferior derecho. Bandas atelectásicas subsegmentarias lingular, en lóbulo medio y segmento basales de lóbulos inferiores mayor izquierda. Opacidades nodulares con atenuación en vidrio esmerilado vidrio esmerilado de 7 y 8 mm en segmento todo superior del lóbulo inferior derecho y dos de 7 mm en segmento anterior de lóbulo superior derecho. Mínimo derrame pleural izquierdo. Corazón de tamaño normal. Calcificaciones en arterias coronarias y en plano valvular aórtico. Arteria pulmonar de calibre normal. Aorta calibre y trayecto conservados. Troncos vasculares supraaórticos de calibres normales. No se identifican adenopatías mediastínicas. Engrosamiento concéntrico en el esófago inferior. Ganglios paraesofágicos inferiores de mayor tamaño que lo habitual. No se identifican lesiones óseas destructivas. Cambio degenerativos de la columna dorsal.
Impresión diagnóstica: Examen sin evidencias de diseminación al tórax por su enfermedad base. Compromiso bronquiolar distal bilateral asociado a discretos focos condensantes en el lóbulo superior izquierdo compatible con un compromiso inflamatorio. ¿Aspiración? Mínimo derrame pleural bilateral.